TC de tórax
Hallazgos: La adenopatía descrita en la región axila derecha ya no es visible, solo visualizando ganglios de tamaño normal. Corazón y vasos mediastínicos de calibre normal, no observo adenopatías mediastínicas o hiliares. No hay derrame pleural ni pericárdico. Tráquea y bronquios principales permeables, no observo focos de condensación. No observo nódulos pulmonares.
Impresión diagnóstica: Resolución de adenopatía axilar derecha.